TOMOGRAFÍA COMPUTADA DE TÓRAX

HALLAZGOS:
Árbol tráqueo-bronquial principal permeable. Pulmones bien insuflados, sin imágenes de condensación. Se observa nódulos calcificados de 3.7 mm en segmento apicoposterior de LSI y de 1.5 mm en segmento superior de LII. Enfisema paraseptal en segmentos apicales. No se observa derrame pleural. Grandes vasos mediastínicos de trayecto y calibre normal. Tronco de arteria pulmonar mide 20 mm. Corazón de tamaño normal. No se observa linfonodos mediastínicos aumentados de tamaño.

IMPRESIÓN:
Dos pequeños nódulos pulmonares con características de benignidad. Enfisema leve.